TC DE TÓRAX

HALLAZGOS:
Tráquea y bronquios principales permeables. Pequeños nódulos bilaterales por impactación mucosa bronquial. Tenues densidades reticulares periféricas en el lóbulo superior izquierdo compatible con cambios actínicos. Corazón de tamaño normal. Pericardio fino. No se observa linfonodos mediastínicos aumentados de tamaño. Nódulo tiroideo y nódulo hep{atico hipodenso sin cambios significativos.

IMPRESIÓN:
Sin evidencias de diseminación intratorácica de primario conocido